DESCRIPCIÓN DE HALLAZGOS:
Árbol traqueo-bronquial principal permeable. Atelectasia subsegmentaria en lóbulo inferior izquierdo. Nódulo pulmonar de 8 mm en segmento basal anteromedial del lóbulo inferior izquierdo (imagen 220), de mayor tamaño respecto estudio anterior. Pequeño nódulo de 3 mm en el segmento basal posterior del lóbulo inferior derecho (imagen 250), sin cambios. Se han hecho evidentes algunos pequeños nódulos en vidrio esmerilado de distribución periférica peribroncovascular en lóbulo superior derecho y también en el segmento apicoposterior del lóbulo superior izquierdo inferior izquierdo. No se observa focos de condensación. No se observa derrame pleural. Corazón de tamaño normal. No se observa derrame pericárdico. Grandes vasos mediastínicos de trayecto y calibre conservados. No se observan adenopatías hiliares ni mediastínicas. Catéter de reservorio de quimioterapia pectoral derecho con extremo distal en vena cava superior. Múltiples lesiones líticas de aspecto agresivo en cuerpos vertebrales y esternón, en mayor número y tamaño respecto a estudio anterior. Acuñamiento y resalte cortical de la plataforma superior de T9, sin cambios significativos.

IMPRESIÓN:
Nódulos en vidrio esmerilado en ambos lóbulos superiores, de aspecto inflamatorio-infeccioso. Nódulo sólido lóbulo inferior izquierdo, de mayor tamaño respecto a estudio anterior. Lesiones líticas vertebrales y en esternón compatibles con metástasis, en mayor número y tamaño respecto a estudio previo.